Hallazgos: Tráquea y bronquios principales permeables. No se observan focos de condensación pulmonar. Pequeño nódulo de 6 mm en el segmento superior del lóbulo inferior izquierdo, con calcificación central, de aspecto benigno ya visible en tomografía computada previa. Pequeño quiste en el segmento anteromedial del lóbulo superior izquierdo, de 13 mm, ya visible en examen previo, probablemente secuelar. Nódulo de 3 mm en el segmento basal anteromedial del lóbulo inferior izquierdo, con calcificación central. Nódulo paracisural de 3 mm en el segmento medial del lóbulo medio derecho. Nódulo paracisural de 3 mm en el segmento basal medial del lobulo inferior derecho. No se observa derrame pleural. Finas bandas atelectásicas basales izquierdas. Silueta cardíaca de tamaño normal. Relación VD/VI mayor a 1. Prominencia del tronco de la arteria pulmonar leve, midiendo 31 mm. No se observan linfonodos mediastínicos mayores a 10 mm. Tampoco se observa derrame pericárdico ni neumotórax. Distensión del esófago, hallazgo que posiblemente guarda relación con su enfermedad de base.
Impresión: Dilatación del tronco de la arteria pulmonar, compatible con hipertensión pulmonar. Examen sin evidencias de compromiso pulmonar por enfermedad mixta del tejido conectivo. Pequeños nódulos pulmonares de aspecto benigno (uno calcificado y dos paracisurales).